Informe de TC de tórax
Hallazgos: Árbol traqueo-bronquial principal permeable. Persisten los cambios cicatrizales caracterizados por disminución de volumen, bronquiectasias cilíndricas y quísticas, calcificaciones nodulares y engrosamiento pleural en los ápices pulmonares y en menor medida en los segmentos superiores de los lóbulos inferiores, de predominio izquierdo. Se han resuelto los focos de relleno alveolar de los lóbulos superiores. Dos nódulos pulmonares sólidos de contornos lobulados presentes en estudio previo, ubicados en el segmento basal anterior del lóbulo inferior derecho, actualmente miden 12 y 7 mm respectivamente (imágenes 184 y 190), no han variado significativamente de tamaño. No se observa derrame pleural. Corazón de tamaño normal. Pericardio sin alteraciones Vasos mediastínicos de trayecto y calibre normales. Escasas placas de ateroma en aorta. No se observa linfonodos aumentados de tamaño. Esqueleto torácico sin lesiones destructivas evidentes. Espondilosis dorsolumbar.
Impresión: Cambios cicatrizales de lóbulos superiores. Nódulos pulmonares derechos de naturaleza indeterminada, estables. Ateromatosis aórtica.